Tomografía computada de tórax

Hallazgos:
Árbol tráqueo-bronquial principal permeable. Atelectasia del lóbulo superior, língula y segmento superior del lóbulo inferior, asociado a bronquiectasias quísticas extensas y calcificaciones pleuropulmonares de aspecto secuelar. Derrame bilateral mayor a derecha. Atelectasia pasiva en el lóbulo inferior derecho. Grandes vasos mediastínicos de trayecto normal. Arteria pulmonar dilatada, mide 33 mm. Ateromatosis cálcica del arco aortico. Corazón aumentado de tamaño, con relación de VD/VI mayor a 1. No se observa linfonodos mediastínicos aumentados de tamaño. Catéter venoso de trayecto anómalo yugulo-subclavio derecho. Sonda enteral con extremo inferior infradiafragmática. Ascitis.

Impresión:
Los hallazgos descritos en pulmón izquierdo son compatibles con secuelas de TBC. Derrame pleural bilateral mayor a derecha. Atelectasia pasiva basal derecha. Signos de hipertensión pulmonar.